HALLAZGOS:
Árbol tráqueo-bronquial principal permeable. Engrosamiento bronquial de predominio en lóbulos inferiores, mayor a derecha. Foco de condensación que compromete parte de los segmentos basal posterior y lateral del lóbulo inferior derecho. Persisten las atelectasias parciales del segmento posterior del lóbulo inferior derecho y del segmento lingular inferior del lóbulo superior izquierdo. Moderado enfisema centrolobulillar bilateral, de mayor cuantía hacia los segmentos superiores, similar que en examen previo. Leve enfisema paraseptal en los segmentos superiores. Los cambios cicatriciales en el segmento ápico-posterior del lóbulo superior izquierdo, con algunas calcificaciones, sin cambios. No se observa nódulos mayores a 4 mm. No se observa derrame pleural ni neumotórax. Corazón de tamaño normal. No se observa derrame pericárdico. El tronco de la arteria pulmonar mide 29 mm. La aorta ascendente mide 35 mm y la descendente mide 29. Placa de ateroma calcificado en la aorta descendente, su cayado y en arterias coronarias. No se observa linfonodos hiliares ni mediastínicos aumentados de tamaño. Las calcificaciones en el lóbulo tiroideo derecho no presentan variaciones. Lesión seudonodular 16 mm en la mama derecha, sin cambios. Leve acuñamiento del cuerpo vertebral T8, sin cambios. No se observa otras lesiones traumáticas ni destructivas en el esqueleto torácico.

IMPRESIÓN:
Foco de condensación basal derecho. Moderado enfisema pulmonar de predominio centro-lobulillar, estable. Resto del estudio sin cambios significativos.